TC de tórax
Hallazgos: Árbol traqueo-bronquial principal permeable. Extensas condensaciones bilaterales parcheadas con broncograma aéreo asociado a imágenes en vidrio esmerilado periférico, de predominio peribroncovascular y periféricas, principalmente en los segmentos medio e inferior de ambos campos pulmonares. Leve derrame pleural izquierdo. Superficies pleurales y pericardio sin alteraciones. Corazón de tamaño aumentado. Dilatación del tronco principal de la arteria pulmonar de hasta 40 mm de diámetro con una relación Ao/Ap menor a 1. Aorta descendente con escasas calcificaciones parietales que no determinan estenosis significativa. Ateromatosis cálcica coronaria. Numerosas adenopatías mediastínicas e hiliares bilaterales, la de mayor tamaño sub-aórtica de hasta 12 mm en su eje menor. Esqueleto torácico sin lesiones. Divertículos de colon sin signos de complicación. Nódulo suprarrenal izquierdo de hasta 22 mm de diámetro con una densidad espontánea de 7 UH compatible con un adenoma.
Impresión: Extensas condensaciones bilaterales parcheadas con broncograma aéreo asociado a imágenes en vidrio esmerilado periférico, de predominio peribroncovascular y periféricas, principalmente en los segmentos medio e inferior de ambos campos pulmonares. Considerar proceso inflamatorio infeccioso en evolución. En el diagnóstico diferencial, puede corresponder a una neumonía en organización. Estudiar en forma dirigida. Leve derrame pleural izquierdo. Numerosas adenopatías mediastínicas e hiliares bilaterales. Severa dilatación de la arteria pulmonar. Corazón de tamaño aumentado. Ateromatosis cálcica aórtica y coronaria. Adenoma suprarrenal izquierdo. Divertículos de colon sin signos de complicación.